TC de tórax

Hallazgos:
Examen técnicamente adecuado, con buena opacificación de la arteria pulmonar y sus ramas principales. No se observan defectos de llene compatibles con trombos. Tronco de la arteria pulmonar de calibre normal, mide 29 mm a nivel de la bifurcación. Cavidades cardíacas de tamaño normal, con una relación VD/VI < 1. Grandes vasos mediastínicos de calibre trayecto normales. Ateromatosis cálcica aórtica. Superficies pleurales y pericardio sin alteraciones. No se observa derrame pleural ni neumotórax. Persisten de similar tamaño a las adenopatías supraclavicular derecha, mediastínicas e hiliares bilaterales conocidas. Árbol traqueo-bronquial principal permeable. Numerosos nódulos pulmonares sólidos bilaterales, de hasta 13 mm, de similar número y tamaño que en el estudio previo. Atelectasias subsegmentarias en el segmento apicoposterior del lóbulo superior izquierdo y en la língula. Numerosas lesiones óseas escleróticas en los cuerpos vertebrales de C7, T3, T6, T10, L3, en algunos de sus elementos posteriores, manubrio esternal, ambas escápulas, clavículas y costillas bilaterales, sin cambios. Hernia de la línea media supraumbilical, con un anillo de 26 mm y contenido adiposo, sin signos de complicación. Filtro de vena cava inferior, de ubicación infrarrenal. Nódulos renales bilaterales, sin cambios.

Impresión diagnóstica:
Examen sin evidencia de tromboembolismo pulmonar. Estabilidad de la metástasis pulmonares y óseas. Adenopatías mediastínicas e hiliares bilaterales, sin cambios. Hernia de la línea media supraumbilical, no complicada. Resto examen sin cambios significativos.